TC de tórax

Hallazgos:
Examen técnicamente adecuado con buena opacificación del tronco arterial pulmonar y sus ramas. No se observan defectos de lleno sugerentes de trombos. El tronco de la arteria pulmonar es de calibre normal, mide 23 mm. Corazón de tamaño normal, con relación VD/VI menor a 1. No se observa derrame pericárdico. No se observan adenopatías mediastínicas, hiliares ni axilares. Superficies pleurales sin alteraciones. Vía aérea central permeable. No se observan focos de condensación ni nódulos sospechosos. No se observa lesiones óseas traumáticas ni destructivas.

Impresión diagnóstica:
Examen negativo para tromboembolismo pulmonar.